Hallazgos:
Artefacto de respiración del paciente Buena opacificación de la arteria pulmonar y sus ramas. No se observan defectos de llene en el árbol arterial pulmonar compatibles con trombos. Tronco de la arteria pulmonar de 35 mm de diámetro. Cámaras cardiacas de tamaño conservado, con relación VD/VI < 1. Como variante anatómica la arteria subclavia derecha nace directamente del cayado aórtico y describe un recorrido retroesofágico, dando posteriormente habitual origen a la arteria vertebral. El resto de los grandes vasos mediastínicos sin alteraciones. Ateromatosis aórtica. En el lóbulo tiroideo izquierdo se identifica una lesión de aspecto quístico, de comportamiento hipovascular que reemplaza por completo el parénquima adyacente y que presenta vasos arteriales en su interior, la cual mide 55 x 48 mm en sus diámetros mayores. Hacia caudal, dicha lesión se extiende hacia la cavidad torácica, hacia el mediastino superior, desplazando la tráquea y esófago hacia la derecha. Hacia cefálico la caracterización de esta lesión es limitada, pero se observa al menos a nivel de C7. No se observan linfonodos mediastínicos mayores a 10 mm en su diámetro mayor. Adenopatía axilar izquierda de 15 mm. Leve a moderado derrame pleural a derecha, leve a izquierda. Pericardio sin alteraciones. Árbol traqueo-bronquial principal permeable. La evaluación del parénquima pulmonar es limitada por artefacto de movimiento, en estas condiciones, existen atelectasias subsegmentarias basales bilaterales y un nódulo de 4 mm en el segmento basal lateral izquierdo, inespecífico. Se identifican además algunas áreas de probable atrapamiento aéreo en ambos lóbulos superiores y lóbulo medio, en este estudio sin fase espirativa. Esqueleto torácico sin lesiones traumáticas ni infiltrativas evidentes.

Impresión:
Examen sin evidencias de tromboembolismo pulmonar Masa de aspecto quístico tabicado en el lóbulo tiroideo izquierdo que se sugiere caracterizar con ecografia. Dilatación del tronco de la arteria pulmonar. Derrame pleural bilateral, leve a moderado a derecha y leve a izquierda.. Adenopatía axilar izquierda. Ateromatosis aórtica.